TC de tórax

Descripción de hallazgos:
La cavidad residual en la región superior del hemitórax derecho no presenta cambios de tamaño. Presenta un pequeño nivel hidroaéreo que también estaba presente en estudio previo. En el pulmón derecho se visualizan múltiples bronquiectasias cilíndricas, actualmente ocupadas por secreciones y asociado a opacidades de condensación periférica en la región basal y media del pulmón derecho. En el pulmón izquierdo se observa un pequeño foco de relleno alveolar peribronquial en el lóbulo superior y múltiples pequeñas opacidades nodulares centrolobulillares, mayores en la región basal compatibles con exudado de las vías aéreas distales. Enfisema pulmonar. Grandes vasos de calibre normal. Ateromatosis aórtica. Prominencia de las cavidades cardíacas derechas. Linfonodos mediastínicos aumentados de tamaño, más probablemente reactivos. En los cortes abdominales destacan múltiples lesiones focales hepáticas hipodensas y con periferia captante. También se observan lesiones focales esplénicas, la mayor de ellas de 2.6 cm.

Impresión diagnóstica:
Secuelas de tuberculosis pulmonar. Numerosas bronquiectasias pulmonares derechas con secreciones en su interior, asociado a condensación periférica en el lóbulo inferior y pequeños nódulos centrolobulillares en el lóbulo inferior izquierdo, de aspecto infeccioso. Cavidad residual en el hemitórax derecho, sin cambios al comparar con estudio previo. Enfisema pulmonar. Múltiples lesiones focales hepáticas y esplénicas que dados los antecedentes clínicos de CA epidermoide son compatibles con metástasis.